HALLAZGOS:
Árbol traqueo-bronquial principal permeable. Bronquiectasias cilíndricas bilaterales con algunos tapones mucosos. Bronquiectasias por tracción con algunas opacidades reticulares bilaterales de predominio en lóbulos inferiores y distribuciones periféricas, con áreas de panalización, más acentuadas a derecha. Moderado enfisema centroacinar. No se identifican nódulos sospechosos. Foco de relleno alveolar periférico en el segmento basal lateral del lóbulo inferior derecho. Engrosamientos pleuropulmonares apicales bilaterales con bronquiectasias por tracción, mayor a derecha. No se observa derrame pleural ni neumotórax. Aurícula izquierda dilatada. Ateromatosis cálcica coronaria. Grandes vasos mediastínicos de trayecto y calibre normales. Ateromatosis cálcica del arco aórtico, del origen de los vasos supraaórticos y aorta descendente, sin determinar estenosis significativa. Leve dilatación de arteria bronquial derecha, que nacen de la aorta descendente proximal No se observan linfonodos mediastínicos aumentado de tamaño. No se observan linfonodos mediastínicos aumentado de tamaño. Fracturas por aplastamiento del cuerpo vertebral de T8, T9 y T11 con adecuado alineamiento del muro posterior. No se identifican lesiones de aspecto agresivo.

IMPRESIÓN:
Enfermedad pulmonar intersticial con patrón compatible con neumonía intersticial usual (UIP). Pequeño foco de condensación basal derecho. Enfisema pulmonar. Aurícula izquierda dilatada. Ateromatosis cálcica aortocoronaria y de los vasos supraaórticos. Fractura por aplastamiento de los cuerpos vertebrales de T8, T9 y T11. Algunas bronquiectasias bilaterales. Dilatación de arteria bronquial derecha.